Hallazgos: Vía aérea principal permeable. No se observan imágenes de condensación. Cambios de aspecto post actínicos en las regiones mediales de ambos campos pulmonares, mayores a izquierda. No se observa derrame pleural ni neumotórax. Grandes vasos mediastínicos de calibre conservado. Corazón de tamaño normal. Linfonodos mediastínicos e hiliares de tamaño normal. Discreto remanente tímico y cambios post quirúrgicos en el mediastino anterior, sin variaciones.
Impresión: Examen sin variaciones respecto a estudios previos.